INFORME DE TC DE TÓRAX

HALLAZGOS:
Condensación del lóbulo inferior derecho con una imagen redondeada hipodensa de 5 cm de diámetro en el segmento anterior con nivel hidroaéreo en su interior . Derrame pleural derecho de leve cuantía que presenta realce de la pleura con contraste y signos sugerentes de organización. Tráquea y bronquio fuente de calibre normal y permeables. Camaras cardiacas de tamaño normal, sin derrame pericárdico. Aorta y troncos supraaórticos permeables con placas de ateroma con pequeña calcificación a nivel del arco aórtico. La aorta ascendente mide 3,8 cm y la aorta descendente 2,9 cm. El tronco de la arteria pulmonar mide 3 cm. Algunos linfonodos mediastínicos, el mayor de ellos mide 10 mm paratraqueal derecho.

IMPRESIÓN DIAGNÓSTICA:
Condensación del lóbulo inferior derecho con absceso pulmonar en el segmento basal anteriorl. Derrame pleural derecho con signos de organización.